Tomografía computada de tórax

Antecedentes:
Neoplasia de ovario recidivado.

Descripción de hallazgos:
Tráquea y bronquios permeables. No se observan focos de condensación ni nódulos sospechosos. Superficies pleurales normales. Aorta torácica y arteria pulmonar de calibre conservado. Corazón de tamaño normal. Linfonodos hiliares y mediastínicos sin alteraciones. Estructura ósea sin lesiones destructivas o infiltrativas.

Impresión diagnóstica:
Examen sin hallazgos de diseminación en el tórax.